Hallazgos:
Vía aérea principal permeable, con algunas secreciones en el lumen de la tráquea y bronquios fuentes. Han aparecido opacidades de relleno alveolar nodulares peribroncovasculares confluentes en todos los lóbulos del pulmón derecho, mayores en el lóbulo medio y, en menor medida, en lóbulo inferior izquierdo y língula. No se observa derrame pleural. Persiste el extenso compromiso adenopático cervical inferior, hiliar y mediastínico descrito en examen previo. Grandes vasos mediastínicos permeables. Corazón de tamaño normal. Catéter yugular derecho con extremo distal en vena cava superior. Esqueleto torácico sin lesiones infiltrativas.

Impresión:
Focos de relleno alveolar bilaterales, compatibles con compromiso inflamatorio - infeccioso. Resto del examen sin cambios significativos.